Informe de TC de tórax

Descripción de hallazgos:
Tráquea y bronquios principales permeables. Leve dilatación bronquiolar cilíndrica los lóbulos inferiores. Secuelas de traqueostomía No se observa focos de condensación, derrame pleural ni nódulos pulmonares sospechosos. Fina banda atelectásica basal izquierda. Corazón de tamaño normal. No se observa derrame pericárdico. Algunas calcificaciones coronarias. Linfonodos mediastínicos menores a 10 mm. Mínima ateromatosis calcificada aórtica. Lóbulo tiroideo izquierdo de menor tamaño. Nódulo hipodenso con calcificaciones en el lóbulo tiroideo derecho de 15 mm. Persiste atrofia de los músculos pectorales izquierdos. Secuelas traumáticas en arcos costales anteriores izquierdos, con fracturas consolidadas, puentes óseos y calcificaciones en las partes blandas adyacentes. No se observa imágenes erosivas ni osteolíticas en la pared costal izquierda. A nivel del séptimo arco costal anterior izquierdo, por sobre los músculos recto abdominal y oblicuo externo, se evidencia aumento de volumen de las partes blandas, con leve retracción del plano cutáneo, sin colecciones, trayectos líquidos ni imágenes vasculares.